TC de tórax

Hallazgos:
Vía aérea principal permeable. No se observa focos de condensación. Atelectasia cicatricial parcial del lóbulo superior izquierdo, posiblemente secundaria a neumonitis actínica. Opacidades reticulares subpleurales bilaterales de predominio basal, con leve engrosamiento septal, aisladas bronquiolectasias por tracción y sin panalización. No se observa nódulos de carácter sospechoso. Material de sutura en ambos lóbulos superiores. Clips quirúrgicos en el hilio pulmonar izquierdo. No se identifica derrame pleural ni nódulos pleurales. Grandes vasos mediastínicos permeables y de calibre conservado, con placas de ateroma parcialmente calcificadas parietales aórticas. Prominencia de arterias bronquiales. Corazón conservado, no se observa derrame pericárdico. No se observa adenopatías. Algunos linfonodos hiliares izquierdos calcificados. Signos de mastectomía izquierda. Pequeño nódulo parcialmente calcificado tiroideo izquierdo. No se observa lesiones óseas infiltrativas. Secuelas de fracturas costales a izquierda.

Impresión:
Sin evidencias de diseminación secundaria. Enfermedad pulmonar difusa con algunos elementos de fibrosis, con patrón de posible UIP. Ateromatosis aórtica. Pequeño nódulo tiroideo izquierdo.